Tomografía computada de tórax
Hallazgos: Árbol tráqueo-bronquial principal permeable. Grandes vasos mediastínicos de trayecto y calibre normal. Opacidades reticulares de predominio basal y periférico con extensas áreas de panalización y asociado a bronquiectasias por tracción. Enfisema paraseptal de predominio en lóbulos superiores. No se observa derrame pleural. Adenopatías mediastínicas en ubicación paratraqueal derecha y subcarinal de hasta 13 mm en su eje menor. Corazón de tamaño normal.
Impresión: Enfermedad pulmonar difusa con elementos de fibrosis pulmonar en patrón tipo UIP. Adenopatías mediastínicas. Enfisema pulmonar.